INFORME DE TC DE TÓRAX

HALLAZGOS:
Examen técnicamente adecuado, con buena opacificación de la arteria pulmonar y sus ramas. Defectos de llenadoe parciales asociados a dilatación de las ramas para los segmentos apical del LSD, superior del LID y anterior y ápico-posterior del LSI, todos compatibles con trombos agudos. El tronco de la arteria pulmonar mide 31 mm de diámetro. Cámaras cardiacas aumentadas de tamaño, con relación VD/VI < 1. Leve ateromatosis coronaria. El resto de los vasos mediastínicos de trayecto y calibre habitual. Ateromatosis cálcica leve aórtica y de vasos supraaórticos. Catéter venoso yugular derecho con extremo distal en vena cava superior. No se observa linfonodos mediastínicos aumentados de tamaño. Se ha desarrollado mínimo derrame pleural bilateral y pericárdico. Árbol traqueo-bronquial principal permeable. Escasas secreciones traqueales. Traqueostomía con extremo distal a 47 mm de la carina. Persiste la dilatación bronquial bibasal. Vidrio esmerilado difuso de menor densidad y extensión, también ha disminuido el engrosamiento septal y se han agregado múltiples opacidades nodulares pequeñas centrolobulillares, que predominan en lóbulos superiores. Han aparecido focos de condensación periféricos en los segmentos basales posterior y lateral del LID y en língula. atelectasias basales posteriores izquierdas. Esqueleto torácico sin lesiones de aspecto agresivo. Sonda enteral avanzada a estómago.

IMPRESIÓN:
Tromboembolismo pulmonar agudo de ramas segmentarias bilaterales, sin signos de sobrecarga ventricular derecha. Leve dilatación del tronco de la arteria pulmonar. Disminución del vidrio esmerilado y del engrosamiento septal y aparición de nódulos y focos de condensación bilaterales. Derrame pleural y pericárdico laminar. Resto del estudio sin cambios.